Hallazgos:
Arbol tráqueo bronquial principal permeables. Pulmones adecuadamente insuflados. No se observan imágenes de condensación. Bandas atelectásicas subsegmentarias en ambas bases pulmonares. Nódulos calcificados menores de 3 mm. en segmento anterior del lóbulo medio, segmento posterior del lóbulo inferior derecho, benignos. Quiste pulmonar de 10 mm., en el segmento posterior del lóbulo inferior derecho. Adenopatía supraclavicular de 9 mm., sin linfonodos mediastínicos aumentados de tamaño. Corazón de tamaño normal. Pericardio sin alteraciones. Grandes vasos mediastínicos son de trayecto y calibre normales. Ateromatosis calcificadas de arteria aorta, supra-aórtica y coronarias. No se observa derrame pleural. Mínimos cambios degenerativos de columna dorsal.

Impresión:
Ganglio supraclavicular izquierdo aumentado de tamaño. Ateromatosis aorto coronaria.